Tomografía computada de tórax
Hallazgos: Árbol tráqueo bronquial principal permeable. No se observan signos de condensación ni nódulos. Superficies pleurales y pericardio sin alteraciones. Bandas atelectasicas subsegmentarias basales izquierdas. Grandes vasos mediastínicos de trayecto y calibre normal. Defecto de llene no oclusivo en rama interlobar derecha con extensión a ramas segmentarias del lobulo superior e inferior. Se observa una adenopatía paraesofágicahipodensa de 20 x 28 mm. en su diámetro . No se observan lesiones óseas traumáticas ni destructivas.
Impresión: Tromboembolía pulmonar. Adenopatía mediastinica paraesofágica. Atelectasia basal izquierda